Tomografía computada de tórax

Descripción de hallazgos:
Árbol traqueo-bronquial principal permeable. No se observan focos de condensación ni nódulos pulmonares. Superficies pleurales y pericardio sin alteraciones. Corazón de tamaño normal. Grandes vasos mediastínicos de trayecto y calibre normales. Ateromatosis aórtica. No se observa linfonodos mediastínicos aumentados de tamaño. Esqueleto torácico sin lesiones. Tiroides aumentada difusamente de tamaño, con algunos linfonodos peritiroideos menores de 10 mm.

Impresión diagnóstica:
Estudio sin evidencia de diseminación en tórax. Ateromatosis aórtica. Bocio difuso.